INFORME DE TC DE TÓRAX
DESCRIPCIÓN DE HALLAZGOS: Árbol traqueo-bronquial principal permeable, con secreciones espumosas traqueales. Tubo de traqueostomia a 6,5 cm de la carina. Catéter multipropósito en la cavidad pleural derecha. Atelectasia parcial del lóbulo inferior y banda atelectásica en el lóbulo medio. Derrame pleural izquierdo impresiona leve. Atelectasia pasiva del lóbulo inferior izquierdo de menor cuantia. Atelectasia subsegmentaria de la língula sin cambios. Corazón de tamaño normal. Mínimo derrame pericárdico, sin cambios. Grandes vasos mediastínicos de trayecto y calibre conservado. Catéter venoso central subclavio derecho, sin cambios. Trombo parcialmente oclusivo de 9 mm adosado a la pared de la vena yugular derecha. Esqueleto torácico sin lesiones. Sonda enteral con extremo distal más allá de la segunda porción del duodeno. Nódulo suprarrenal derecho sin cambios.
IMPRESIÓN: Examen sin cambios significativos al comparar con estudio anterior Trombo, con oclusión parcial, en vena yugular derecha.